TC de tórax
Hallazgos: Tráquea y bronquios principales permeables. Persiste compromiso pulmonar difuso caracterizado por opacidades reticulares intra e interlobulillares, bronquiloectasias por tracción, pequeñas interfases irregulares asociado a opacidades en vidrio esmerilado, de distribución tanto central como periférica y cierto predominio en los lóbulos superiores. Hay un área de quistes subpleurales agrupados hacia posterior en el lóbulo superior derecho. Defecto post quirúrgico y línea hiperdensa de sutura en el segmento lateral del lóbulo medio por biopsia quirúrgica previa. Al comparar con el estudio previo disponible los hallazgos a nivel pulmonar no han experimentado variaciones significativas. Adenopatía mediastínica paratraqueal anterior de 10 mm, sin variación respecto a estudio previo. Corazón de tamaño normal. El tronco de la arteria pulmonar tiene un diámetro transverso de 22 mm que se encuentra dentro de lo normal. En cortes abdominales llama la atención aumento de tamaño y disminución heterogénea de la densidad del hígado. Elevación del hemidiafragma derecho con fenómenos atelectásicos en esa base pulmonar.
Impresión diagnóstica: Control de enfermedad pulmonar difusa que corresponde a neumonia intersticial por hipersensibilidad, con elementos de fibrosis, sin variaciones significativas respecto a estudio previo. Hígado graso difuso..